TC DE TÓRAX

HALLAZGOS:
Adecuado contraste de la arteria pulmonar y sus ramas principales. No se observa defectos de llene sugerentes de trombos. Tronco de la arteria pulmonar de calibre conservado. Corazón de tamaño normal, con adecuada relación entre sus cámaras. Aumento de grosor de la pared del VI. Aorta torácica de calibre normal. No se observa adenopatías mediastínicas. Sonda enteral avanzada a abdomen. Derrame pleural laminar izquierdo. Ascenso del hemidiafragma derecho. Vía aérea principal permeable. Atelectasia parcial de los lóbulos inferiores. No se observa condensaciones ni nódulos sospechosos. Catéter central derecho con extremo distal insinuado en aurícula derecha. Fracturas no desplazadas de arcos costales anteriores bilaterales y leve del cuerpo esternal con signos de consolidación en evolución.

IMPRESIÓN DIAGNÓSTICA:
Sin evidencias de tromboembolismo pulmonar. Atelectasias bibasales.